Tomografía computada de tórax
Descripción de hallazgos: Árbol traqueobronquial permeable. Atelectasia del segmento lingular inferior. Bandas atelectásicas lineales en ambos lóbulos superiores y lóbulo medio. Derrame pleural bilateral asociado a condensación atelectásica de segmentos basales de ambos lóbulos inferiores, de mayor cuantía que en examen previo. Aorta de calibre conservado y permeable, con disminución de la densidad del lumen compatible con anemia. No se observa adenopatías mediastínicas. Corazón de tamaño normal.
Impresión diagnóstica: Derrame pleural bilateral de de mayor cuantía que en examen previo. Atelectasia del segmento lingular inferior.